Descripción de hallazgos:
Tráquea y bronquios de calibre normal, permeables. No se identifican lesiones nodulares pulmonares ni áreas de condensación. Linfonodo sub cisural en lóbulo inferior derecho de 3 mm. No hay evidencias de derrame pleural. Corazón de tamaño normal. Arteria pulmonar de calibre conservado. Aorta de calibre y trayecto normales. Tronco vasculares supraaórticos de calibre conservada. Pequeña placa calcificada en el tronco braquiocefálico. No se identifican adenopatías en mediastino. Linfonodo de 5 mm retrocrural derecho, levemente aumentado de tamaño (imagen 271). Nódulos mamarios bilaterales, algunos hipodensos de hasta 36 mm a derecha y 31mm de la izquierda. No se identifican lesiones óseas destructivas.

Impresión diagnóstica:
Examen sin evidencias de diseminación pulmonar ni mediastínica por su patología de base. Leve ateromatosis cálcica en tronco braquiocefálico. Nódulos mamarios bilaterales que se sugieren mejor caracterizar mediante estudio dirigido.